HALLAZGOS:
Catéter venoso central subclavio derecho con extremo distal en atrio ipsilateral, sin cambios. Examen técnicamente adecuado, con buena opacificación de la arteria pulmonar y sus ramas. Imágenes hipodensas en el lumen de las ramas de la arteria pulmonar para el segmento anterior del lóbulo superior derecho, con extensión a ramas subsegmentarias, compatibles con trombos. Tronco de la arteria pulmonar de 30 mm de diámetro. Cámaras cardiacas de tamaño conservado, con relación VD/VI < 1. Ateromatosis coronaria. Grandes vasos mediastínicos de trayecto calibre normales. Placas parietales calcificadas en el arco aórtico, aorta descendente y en el origen del tronco arterial braquiocefálico y de arteria subclavia izquierda. No se observan linfonodos mediastínicos mayores a 10 mm. Leve derrame pleural izquierdo. No se observa derrame pleural a derecha. Pericardio sin alteraciones. Árbol traqueo-bronquial principal permeable. Tubo de ventilación con extremo distal a 18 mm de la carina. Atelectasia parcial de ambos lóbulos inferiores, mayor a izquierda. Leve espondilosis dorsal. Esqueleto torácico sin lesiones traumáticas a nivel torácico. Ascenso del hemidiafragma derecho. Se ha instalado sonda de alimentación que pasa a través del esófago con extremo distal en estómago.

IMPRESIÓN:
Examen sin hallazgos sugerentes de neumonía por COVID-19. Tromboembolismo pulmonar derecho segmentario de aspecto agudo, sin signos de sobrecarga ventricular derecha. Tubo de endotraqueal de inserción baja. Atelectasia parcial de ambos lóbulos inferiores. Leve derrame pleural izquierdo. Leve dilatación del tronco arteria pulmonar. Ateromatosis aortocoronaria y de vasos supraaórticos. Espondilosis dorsal.